Informe de TC de tórax

Hallazgos:
La aorta y la arteria pulmonar son de calibre normal y no muestran engrosamientos parietales, tampoco se observa otras alteraciones. Troncos supraaórticos de calibre normal, permeables, sin áreas estenóticas ni dilatadas. Corazón de tamaño normal. No hay derrame pleural ni pericárdico. Tráquea y vía aérea central permeable. En ambos campos pulmonares se observa pequeños nódulos de diámetro inferior a los 4 mm, no cavitados. No observo neumotórax. No observo adenopatías mediastínicas.

Impresión:
Examen sin lesiones torácicas características de vasculitis. Diminutos nódulos pulmonares de aspecto indeterminado.